Informe de TC de tórax
Hallazgos: Árbol tráqueo-bronquial principal permeable. Clip quirúrgico en relación a amputación del bronquio del lóbulo superior izquierdo. disminución de calibre de la traquea proximal, aparentemente secundaria a lesión de un anillo cartilaginoso (alcanza un diámetro de 11 mm). Grandes vasos mediastínicos de trayecto conservado, con aumento del diámetro del tronco pulmonar que alcanza 33mm, sugerente de hipertensión pulmonar. En segmentos basales posteriores de los lóbulos inferiores, se observan áreas de panalización o enfisema asociado a fibrosis. Áreas de engrosamiento intralobulillar de predominio periférico, bilateral, asociado a bronquiolectasias por tracción y vidrio esmerilado. No se observan sombras de condensación ni nódulos. No se observa derrame pleural. Múltiples linfonodos mediastínicos, no aumentados de tamaño. Corazón de tamaño normal. Los segmentos visibles del abdomen no presentan alteraciones
Impresión: Enfermedad pulmonar difusa, con elementos de fibrosis, sin atributos de especificidad (patrón no típico de UIP). Lobectomía superior izquierda. Leve estenosis de traquea proximal. Probable hipertensión pulmonar.